TC de tórax

Hallazgos:
Vía aérea principal permeable. No se observa imágenes de condensación. Tenue opacidad focal en vidrio esmerilado en la periferia del segmento basal posterior del lóbulo inferior derecho. Pequeños nódulos pulmonares bilaterales menores de 3 mm. No se observa derrame pleural. Grandes vasos mediastínicos de calibre conservado. Corazón de tamaño normal. Linfonodos mediastínicos e hiliares de tamaño normal, con algunos de ellos parcialmente calcificados. Hernia hiatal por deslizamiento.

Impresión:
Pequeños nódulos pulmonares de naturaleza indeterminada. Tenue opacidad focal en vidrio esmerilado en el lóbulo inferior derecho, inespecífica. Hernia hiatal por deslizamiento.